Informe de TC de tórax
Descripción de hallazgos: Aorta de calibre habitual, elongada, con leve dilatación de la porción descendente. No se observa imagen sugerente de hematoma intramural, disección de la íntima ni úlcera penetrante. El tronco de la arteria pulmonar se observa de calibre normal, sin defectos de llene hasta ramas segmentarias. Corazón de tamaño normal alto, presentan engrosamiento difuso de la pared del ventrículo izquierdo. Arbol traqueobronquial principal permeable. Atelectasia compresiva del parénquima pulmonar adyacente a la aorta descendente elongada. No se observan otros focos de condensación ni nódulos pulmonares. No se observa derrame pleural ni neumotórax. Nodulo hipodenso de 5 mm de diámetro en el lobulo tiroideo derecho.
Impresión: Examen negativo para disección aórtica. Elongación y dilatación de la aorta torácica descendente e hipertrofia ventricular izquierda, probablemente en el contexto de hipertensión crónica. Nódulo tiroideo derecho.